Tomografía computada de tórax

Hallazgos:
Árbol traqueo bronquial principal permeable. No observo focos de condensación. Banda pleuropulmonar en segmento medial del lóbulo medio, sin cambios. Ha aparecido leve retículo periférico y engrosamiento liso de los septos en ambas bases pulmonares, que persisten en adquisiciones en prono. No han aparecido nódulos pulmonares sospechosos. Tenue opacidad focal en vidrio esmerilado mal definida en la periferia del lóbulo superior derecho inespecífica (imagen 114), pudiera ser de origen inflamatorio. Grandes vasos mediastínicos permeables, de trayecto y calibre normales. Mínimas calcificaciones en arco aórtico y arteria subclavia izquierda. Catéter de quimioterapia con reservorio en región pectoral derecha y extremo distal en vena cava superior. Superficies pleurales y pericardio sin alteraciones. Linfonodos axilares y mediastínicos menores de 10 mm. Los linfonodos axilares de mayor tamaño miden 8 y 7 mm a derecha e izquierda respectivamente, lo cual no ha variado significativamente. Linfonodo paracardíaco derecho se mantiene de 5 mm. Nódulo mamario derecho sin cambios. Esqueleto torácico sin lesiones agresivas. Resto del estudio sin nuevos hallazgos.

Impresión diagnóstica:
Signos incipientes de compromiso pulmonar intersticial, que pudiera estar en contexto de tratamiento (quimioterapia). Se sugiere controlar. Linfonodos en seguimiento sin cambios significativos. Nódulo mamario derecho estable. Ateromatosis aortica y supraaórtica.